TOMOGRAFÍA COMPUTADA DE TÓRAX
DESCRIPCIÓN DE HALLAZGOS: Vía aérea principal permeable. Algunos focos de vidrio esmerilado han desaparecido y otros presentan menor atenuación. No se han agregado nuevos. Nódulo pulmonar sólido bilobulado de 22 mm ya no se observa, persistiendo pequeño foco de vidrio esmerilado y atelectasia lineal en esta zona. Nódulos izquierdo y otros dos en el segmento superior del lóbulo inferior derecho (imágenes 152 y 158), todos de menor tamaño. No han aparecido nuevos nódulos. Superficies pleurales y pericardio sin alteraciones. Corazón de tamaño normal. Grandes vasos mediastínicos de trayecto y calibre normales. No se observan linfonodos mediastínicos aumentados de tamaño. Linfonodo calcificado abdominal, adyacente a la vena cava inferior, sin cambios. Esqueleto torácico sin lesiones.
IMPRESIÓN DIAGNÓSTICA: Disminución significativa de actividad inflamatoria de su enfermedad de base. Escasos focos de vidrio esmerilado residuales.